INFORME DE TC DE TÓRAX
HALLAZGOS: Traqueostomía, bien posicionada. Atelectasias en lóbulos inferiores, de menor magnitud, a derecha asociada a leve ascenso del hemidiafragma. Han disminuido las imágenes de condensación en el segmento posterior del LSD, con aparición de pequeños focos periféricos en el segmento apical del mismo lóbulo y en el segmento anterior del lóbulo superior izquierdo. Derrame pleural bilateral laminar, de menor cuantía. Superficie pericárdica sin alteraciones ni derrame. Corazón de tamaño normal. Grandes vasos mediastínicos de trayecto normal. Trombosis parcial de la vena yugular interna derecha, el tronco de la vena cava superior se ha desplazado hacia caudal, insinuándose en la aurícula derecha. No se observa adenopatías mediastínicas. Esqueleto óseo sin lesiones destructivas o infiltrativas evidentes. Catéteres yugular izquierdo y subclavio derecho con extremos distales en vena cava superior. Sonda enteral avanzada al duodeno. Ha aparecido un nódulo bien delimitado sólido de 9 mm en el tejido adiposo subcutáneo de la región pectoral derecha, inespecífico.
IMPRESIÓN: Regresión parcial del foco de condensación del LSD y aparición de nuevos pequeños focos periféricos en lóbulos superiores. Atelectasias bilaterales de menor magnitud. Derrame pleural laminar bilateral, de menor magnitud. Trombosis de la vena yugular derecha y aurícula derecha.